TC de tórax

Hallazgos:
Vía aérea principal permeable. Enfermedad pulmonar difusa caracterizada por opacidades en vidrio esmerilado pulmonares bilaterales de predominio periférico en lóbulos inferiores, los que se encuentran disminuidos de volumen, se asocia a bronquiectasias por tracción, de distribución homogénea, sin panalización.

Impresión diagnóstica:
Se ha resuelto un pequeño foco de condensación periférico paracisural en el lóbulo superior derecho. Pequeños nódulos pulmonares estables. No se observa nódulos de carácter sospechoso. No se identifica derrame pleural. Tronco de la arteria pulmonar de calibre en el límite normal superior, mide 29 mm aunque su relación con la aorta ascendente es mayor de 1. El resto de los grandes vasos mediastínicos de calibre normal. Corazón de tamaño normal. No se observa derrame pericárdico. Linfonodos mediastínicos de tamaño normal. Pequeña hernia hiatal por deslizamiento. No se observa lesiones óseas destructivas. Impresión: Enfermedad pulmonar difusa fibrosante, con patrón compatible con NSIP, en contexto de enfermedad de base, con mínima progresión.